Informe de TC de tórax
Descripción de hallazgos: Árbol traqueo-bronquial principal permeable. No identifico imágenes de condensación ni nódulos. Cicatriz retráctil parcial del lóbulo superior izquierdo por radioterapia, que ha disminuido de volumen con respecto al estudio previo. Superficies pleurales y pericardio sin alteraciones. Corazón de tamaño normal. Grandes vasos mediastínicos de calibre y trayecto conservado. No se identifican linfonodos mediastínicos aumentados de tamaño. Adenopatías cervicales bajas, de tamaño similar respecto a estudio previo, la mayor a derecha que mide 13 mm de diámetro menor, adenopatías retropectorales izquierdas de hasta 15 mm. Esqueleto torácico sin lesiones óseas traumáticas ni destructivas. Cambios postquirúrgicos y retracción en la mama izquierda en región axilar ipsilateral. Reservorio de quimioterapia yugular derecho extremo distal en vena cava superior.
Impresión diagnóstica: Adenopatías cervicales bajas y retropectorales, de similar tamaño. Cambios post radioterapia en el lóbulo superior izquierdo, con un mayor grado de retracción.